Hallazgos: Árbol traqueo-bronquial principal permeable. En la cara postero-lateral izquierda entre la 7ma y 8va costilla se observa foco de opacidad pulmonar del lóbulo inferior izquierdo, de aproximadamente 28 mm de longitud, que contacta la cúpula diafragmática ipsilateral, sin signos claros de perforación de esta ni de neumoperitoneo. Leve-moderado hemotorax izquierdo con mínimo neumotórax y atelectasia pasiva basal subsegmentaria posterior ipsilateral. Pericardio sin alteraciones. Corazón de tamaño normal. Grandes vasos mediastínicos de trayecto y calibre normales. No se observan linfonodos mediastínicos aumentados de tamaño. Esqueleto torácico sin lesiones. Enfisema de partes blandas de la pared torácica postero-lateral izquierdo.
Impresión: Opacidad pulmonar basal izquierda que impresiona corresponder a foco de contusión pulmonar sin poder descartar que existe un foco de laceración pulmonar subyacente. Leve-moderado hemotorax izquierdo con atelectasia pasiva postero-basal ipsilateral. Leve enfisema de partes blandas de la pared torácica postero-lateral izquierda.